Informe de TC de tórax
Hallazgos: Extensa masa pulmonar ocupando todo el lóbulo superior izquierdo, con signos de infiltración de pleura y mediastino, comprometiendo además el bronquio para el lóbulo superior, la arteria pulmonar superior izquierda y la vena pulmonar superior izquierda. Conglomerado de adenopatías subcarinales y paratraqueales izquierdas que hacen un todo continuo con la masa pulmonar del LSI. Adenopatía paratraqueal superior derecha . Adenopatía hiliar derecha necrótica de 12 mm. Múltiples adenopatías precardíacas de hasta 11 mm. Adenopatía de la cadena mamaria interna izquierda de 10 mm. Derrame pleural moderado a izquierda y leve a derecha, loculado, asociado a engrosamiento pleural irregular difuso a izquierda y parcial a derecha que se extiende a los planos cisurales. Atelectasia lobar inferior izquierda pasiva secundaria al derrame pleural.. Grandes vasos mediastínicos de calibre trayecto normales. Algunas placas calcificadas en el arco aórtico. Corazón de tamaño normal. Fractura por aplastamiento del cuerpo vertebral de T3. Espondilosis dorsal. Hernia hiatal.
Impresión diagnóstica: Tumor pulmonar del lóbulo superior izquierdo con signos sugerentes de enfermedad metastásica avanzada,